TOMOGRAFÍA COMPUTADA DE TÓRAX
DESCRIPCIÓN DE HALLAZGOS: Examen con leve artefacto de movimiento. Buena opacificación de la arteria pulmonar y sus ramas. No se observan defectos de llene en el árbol arterial pulmonar compatibles con trombos. Tronco de la arteria pulmonar de 37 mm de diámetro. Corazón aumentado de tamaño con aumento relativo del tamaño de cavidades derechas. No se observa derrame pericárdico. Grandes vasos mediastínicos de trayecto conservado. La aorta ascendente mide 44 mm de diámetro. Algunos linfonodos mediastínicos menores a 10 mm. Moderado derrame pleural izquierdo asociado a atelectasia parcial del lóbulo inferior ipsilateral. Mínimo derrame pleural derecho, asociado a finas bandas atelectásicas basales derechas. Tráquea y bronquios principales permeables, con tubo traqueal en posición monobronquial derecha. Dispositivo tipo Amplatzer en orejuela izquierda. No se observa imágenes de condensación. Cambios degenerativos de columna dorsal.
IMPRESIÓN: Examen sin evidencias de tromboembolismo pulmonar. Signos de hipertensión pulmonar. Dilatación de la aorta ascendente. Moderado derrame pleural izquierdo asociado a atelectasia parcial del lóbulo inferior ipsilateral.